Informe de TC de tórax

Hallazgos:
Examen técnicamente adecuado, con buena opacificación de la arteria pulmonar y sus ramas. No se observan defectos de llene endovasculares en el árbol arterial pulmonar compatibles con trombos. Tronco de la arteria pulmonar de 26 mm de diámetro. Relación VD/VI < 1. Ambos valores en rango normal. Grandes vasos mediastínicos sin alteraciones. Linfonodos mediastínicos menores de 10 mm. Corazón de tamaño normal. No se observa derrame pericárdico. Derrame pleural izquierdo de escasa cuantía. Árbol traqueo-bronquial principal permeable. Pulmones adecuadamente insuflados, con focos de condensación en ambas bases pulmonares, mayor a derecha. No se identifican nódulos. Esqueleto torácico sin lesiones. Sonda enteral cursando por el esófago, con su extremo distal en estómago.

Impresión diagnóstica:
Examen sin evidencias de tromboembolismo pulmonar. Focos de condensación pulmonar bibasales, mayor a izquierda. Leve derrame pleural izquierdo.